INFORME DE TC DE TÓRAX

DESCRIPCIÓN DE HALLAZGOS:
Árbol traqueo-bronquial principal permeable, de paredes engrosadas. Pulmones hiperinsuflados. Enfisema centrolobulillar y paraseptal, de predominio en lóbulos superiores. Opacidades centrolobulillares, alguna de ellas con morfología de árbol en brote en lóbulos superiores y segmentos superiores de lóbulos inferiores. Imágenes de retículo intralobulillar en segmento lingular y lóbulos inferiores. No se aprecia panalización. No se observa imágenes de condensación. Nódulos sólidos bilaterales, el mayor de 5 mm en el segmento apical del LSD (imágenes 22, 30, 31, 49, 69, 89). Superficies pleurales y pericardio sin alteraciones. No se observa derrame pleural. Corazón de tamaño normal. Calcificaciones coronarias y del plano valvular aortico. Aorta y arteria pulmonar de calibre normal. Placas parietales calcificadas en aorta y vasos supra-aorticos. Adenopatías paraesofágicas inferiores, subcarinales e hiliares de hasta 34 mm. Dilatación esofágica difusa, con un divertículo de 13 x 7 mm en relación al arco aortico. Hemangioma del cuerpo vertebral de T3 y T5.

IMPRESIÓN DIAGNÓSTICA:
Enfisema pulmonar moderado. Signos de inflamación de la vía aérea, con focos de bronquiolitis infecciosa. Algunos signos de enfermedad pulmonar fibrosante, patrón inconsistente con UIP. Nódulos pulmonares bilaterales, de naturaleza indeterminada. Adenopatías mediastínicas e hiliares, inespecíficas. Ateromatosis aorto-coronaria y de vasos supra-aorticos. Calcifiacaciones del plano valvular aortico.